Tomografía computada de tórax
Hallazgos: Tráquea y bronquios principales permeables, de calibre normal. Pulmones adecuadamente insuflados. Múltipes focos en vidrio esmerilado panlobulares de predominio periférico y más extensos en las bases. Pequeños focos de condensación periféricos en ambos lóbulos inferiores. Atelectasias subsegmentarias bibasales. No se observa derrame pleural ni neumotórax. Adenopatía subcarinal de 12 mm. Corazón de tamaño normal. No se observa derrame pericárdico. Grandes vasos mediastínicos de trayecto y calibre normal. Esqueleto torácico sin lesiones infiltrativas ni traumáticas evidentes.
Impresión diagnóstica: Hallazgos descritos son altamente sugerentes de neumonía por covid-19. Adenopatía subcarinal.